Descripción de hallazgos: Al comparar con estudio anterior persisten los focos de condensación con broncograma aéreo en ambas regiones basales asociado a leve derrame pleural. También hay una leve condensación y disminución de volumen en el segmento posterior del lóbulo superior derecho. Se han agregado extensas opacidades de relleno alveolar y vidrio esmerilado de distribución preferentemente peribronquial en ambos pulmones, lo que puede estar en el contexto de compromiso de extensión de su compromiso infeccioso o una neumonia organizada. No se observa neumotórax. Grandes vasos y corazón sin cambios. Linfonodos mediastínicos levemente aumentados de tamaño, sin cambios. Vía venosa con extremo en vena cava superior.
Impresión: Condensación en ambos lóbulos inferiores asociado a leve derrame pleural sin cambios significativos al comparar con estudio anterior. Las opacidades en vidrio esmerilado y de condensación peribronquial descrita puede estar en el contexto de una extensión de su compromiso infeccioso o una respuesta inespecífica pulmonar (neumonia organizada).